INFORME DE TC DE TÓRAX
DESCRIPCIÓN DE HALLAZGOS: Tubo endotraqueal en bronquio fuente derecho. Foco de condensación en ambos lóbulos inferiores extensos. No se observa neumotórax ni derrame pleural. El tronco de la arteria pulmonar se observa de calibre normal. No se identifica defecto de llene sugerente de trombos. Aorta de calibre normal con placas calcificadas en sus paredes. Cámaras cardíacas de tamaño normal. Línea venosa en vena cava superior.